Informe de TC de tórax
Hallazgos: Se logra adecuado contraste a nivel de arteria pulmonar y ramas segmentarias. No se observan defectos de llene sugerentes de trombos. Arteria pulmonar a nivel de la bifurcación de calibre aumentado, con un diámetro de 32 mm. Corazón de tamaño aumentado a expensas de las 4 cámaras. Calcificaciones en el anillo valvular mitral. Grandes vasos mediastínicos de trayecto y calibre normal. Calcificaciones de la aorta, tronco braquiocefálico derecho, carótida izquierda y arterias coronarias. Árbol tráqueo-bronquial principal permeable. Pulmones bien insuflados. Densidades focales en vidrio esmerilado en segmentos posteriores de lóbulos inferiores y discreto engrosamiento del intersticio peribroncovascular, sugerente de edema intersticial. Atelectasia en el segmento lateral de lóbulo medio. Derrame pleural bilateral, de moderada cuantía a derecha y de escasa cuantía a izquierda. No se observa linfonodos mediastínicos aumentados de tamaño. Linfonodo subcarinal de 10 mm calcificado. Marcapasos en pared torácica izquierda, con electrodo continuo que alcanza el ventrículo derecho. Masa sólida del lóbulo tiroideo izquierdo de 32 mm. Edema del tejido celular subcutáneo. Espondilosis.
Impresión: Examen negativo para tromboembolismo pulmonar. Signos de edema pulmonar. Cardiomegalia con signos de insuficiencia cardiaca. Signos de hipertensión pulmonar. Derrame pleural bilateral, de moderada cuantía de derecha. Calcificación del anillo valvular mitral. Ateromatosis aórtica, de los troncos arteriales supraaórticos y de arteria coronaria. Masa tiroidea.